TC de tórax

Hallazgos:
Árbol traqueo-bronquial principal permeable. Parénquima pulmonar sin imágenes de condensación. Tenues nódulos centrolobulillares en ambos campos pulmonares de predominio en lóbulos superiores, sin variación respecto a exámenes previos. Múltiples nódulos calcificados bilaterales. Elemento denso de sutura en LSI. Grandes vasos mediastínicos de calibre y trayecto conservado. Calcificaciones parietales en aorta descendente y origen de arteria subclavia izquierda. No se observan linfonodos aumentados de tamaño. Corazón de tamaño normal. Superficies pleurales y pericárdicas sin alteraciones. No se observa derrame pleural. Esqueleto torácico sin alteraciones.

Impresión:
Cambios postquirurgicos del LSI, no hay condensación residual. Tenues nódulos bilaterales sugerentes de bronquiolitis, estables.